Tomografía computada de tórax
Hallazgos: Extensa imagen de ocupación del espacio aéreo en el LSI que compromete principalmente la língula, de morfología triangular, limitado por la cisura mayor. Sus contornos superiores son nodulares y en su espesor se observan algunas calcificaciones pequeñas. No se identifica broncograma aéreo. Foco de condensación periférico del segmento anterior del LSD, de contorno lobulado y en algunos cortes espiculado, de similares características a la lesión del LSI, que mide 3,5 cm. También se observa una lesión periférica nodular en el segmento medial del LM de 26 mm. En el resto del parénquima pulmonar no se observan nódulos o focos de condensación. Superficies pleurales normales. Grandes vasos del mediastino de trayecto y calibre normal. Placas de calcio en la pared aórtica. Corazón de tamaño normal. No se identifican adenopatías hiliares o mediastínicas. Estructura ósea conservada.
Impresión diagnóstica: Masas pulmonares bilaterales. Su aspecto radiológico es inespecífico. Podría corresponder a una infección crónica o una enfermedad neoplásica. Una vasculitis parece menos probable.